Informe de TC de tórax

Descripción de hallazgos:
Vía aérea principal permeable. No se observa focos de condensación. Leve enfisema pulmonar de predominio paraseptal. Nódulos pulmonares sólidos de 4 mm en el segmento posterior del lóbulo superior derecho (imagen 128), de 4 mm en el segmento basal medial del lóbulo inferior derecho (imagen 180) y subpleural en el segmento apicoposterior del lóbulo superior izquierdo de 6 mm (imagen 78). No se observa derrame pleural. Superficie pleural lisa. Grandes vasos mediastínicos permeables y de calibre conservado. Placas de ateroma parcialmente calcificadas aórticas. Corazón de tamaño normal. No se observa derrame pericárdico. Calcificaciones coronarias. No se observa linfonodos mediastínicos aumentados de tamaño. Pequeño nódulo hipodenso tiroideo izquierdo 8 mm. Esqueleto torácico sin lesiones destructivas.

Impresión:
Nódulos pulmonares bilaterales de naturaleza indeterminada. Leve enfisema pulmonar. Ateromatosis aortocoronaria.